Tomografía computada de tórax

Descripción de hallazgos:
Tráquea y vía aérea principal permeables. Pequeño nódulo pulmonar en el segmento basal posterior del lóbulo inferior derecho, de 2,6 mm, calcificado. No se identifican focos de condensación. No se ve derrame pleural ni neumotórax. Grandes vasos mediastínicos de morfología habitual. El tronco de la arteria pulmonar mide 2,3 cm. No se identifican linfonodos aumentados de tamaño mediastínicos. Corazón de tamaño normal, sin signos de derrame pericárdico. Nodulo de 8 mm en el lobulo tiroideo izquierdo.

Impresión:
Nódulo pulmonar derecho de aspecto benigno. Nodulo tiroideo.